TC de tórax

Descripción de hallazgos:
Adecuado contraste de arteria pulmonar y ramas segmentarias. No se observan defectos de llene sugerentes de trombos. Arteria pulmonar mide 29 mm a nivel del tronco. Cámaras cardiacas de tamaño normal, sin desviación de septo y con relación VD/VI menor a 1. Calcificaciones en arterias coronarias. Aorta permeable con palcas de ateroma parietales. Árbol tráqueo-bronquial principal permeable. Pulmones bien insuflados, sin imágenes de condensación. Bandas densas curvilíneas subpleurales en lóbulos inferiores y en lóbulo medio, asociándose en este último a imágenes micronodulares centrolobulillares. Focos de engrosamiento de pleura parietal y mediastínica calcificadas bilaterales. No se observa derrame pleural. Linfonodos mediastínicos de morfología normal. . Tiroides aumentada de tamaño, con extensión del lóbulo izquierdo al tórax y con algunas imágenes nodulares hipodensas de hasta 10 mm.

Impresión diagnóstica:
Examen sin evidencias de tromboembolismo pulmonar. Hallazgos compatibles con enfermedad pleuropulmonar relacionada a asbesto. Bocio nodular con componente intratorácico. Ateromatosis cálcica aórtica y de arterias coronarias.